Tomografía computada de tórax

Descripción de hallazgos:
Árbol tráqueo bronquial principal permeable. No se identifican focos de condensación. Pequeño nódulo calcificado de 2 mm en el segmento basal lateral del lóbulo inferior derecho. No se identifican nódulos sospechosos. Superficies pleurales y pericardio sin alteraciones. Corazón de tamaño normal. Grandes vasos mediastínicos de calibre y trayecto habituales. No se identifican linfonodos mayores de 10 mm. Esqueleto torácico sin lesiones infiltrativas. Nódulos tiroideos algunos con zonas calcificadas de hasta 18 mm bilaterales. Mastectomía izquierda.

Impresión:
Examen sin evidencias de diseminación torácica de primario conocido. Nódulos tiroideos.